Informe de TC de tórax

Descripción de hallazgos:
Tráquea y árbol bronquial principal permeable. No se observan focos de condensación ni nódulos sospechosos. Atelectasias en banda de lóbulo inferior izquierdo. No se observa derrame pleural ni neumotórax. Corazón de tamaño aumentado. No se observa derrame pericárdico. Aneurisma gigante de la aorta ascendente, el cual provoca compresión de la arteria pulmonar derecha, la vena cava superior y en menor medida la vena pulmonar superior derecha. El tronco de la arteria pulmonar mide 23 mm. Ateromatosis calcificada de la raíz aórtica y arco aórtico. No se observan linfonodos mediastínicos aumentados de tamaño. No se observan lesiones óseas de aspecto agresivo.

Impresión diagnóstica:
Examen sin evidencia de diseminación torácica. Aneurisma gigante de la aorta ascendente.